Tomografía computada de tórax

Descripción de hallazgos:
La arteria pulmonar principal mide 47 mm. La arteria pulmonar derecha 38 mm, la izquierda 30 mm en el plano axial. Dilatación de arterias segmentarias y subsegmentarias, con afinamiento progresivo hacia distal en el parénquima pulmonar. No se observan trombos. Corazón aumentado de tamaño dependiente de las cavidades derechas. El eje axial del ventrículo derecho mide 60 mm. Aplanamiento del septo interventricular. Engrosamiento de la pared del ventrículo derecho. No se observan trombos en las cavidades cardiacas. Aorta de calibre normal con placas de ateroma en su pared. Troncos supraaórticos de calibre normal permeable. Retorno venosos sistémicos y pulmonares normales. Tráquea y bronquios permeables, de calibre normal. Parénquima pulmonar de estructura conservada, sin nódulos. Leve patrón de atenuación en mosaico de parénquima. Superficies pleurales normales.

Impresión diagnóstica:
Hallazgos compatibles con hipertensión pulmonar. Signos de sobrecarga ventricular derecha. Sin evidencias de tromboembolismo pulmonar.